INFORME DE TC DE TÓRAX

HALLAZGOS:
Vía aérea principal permeable. No se observa imágenes de condensación. Nódulo sólido subpleural basal izquierdo, actualmente mide 6 mm, sin cambios significativos. No han aparecido nuevos nódulos. No se observa derrame ni engrosamientos pleurales. Corazón de tamaño normal. Grandes vasos del mediastino de calibre normal. No se observa adenopatías mediastínicas. Nódulo tiroídeo izquierdo de 8 mm hipodenso. Foco de enostosis en cuerpo y pedículo de vértebra T1. No se observan lesiones óseas destructivas. Pequeñas calcificaciones en región mamaria derecha. Hernias diafragmáticas posteriores bilaterales, con contenido adiposo

IMPRESIÓN:
Nódulo pulmonar basal izquierdo subpleural, sin cambios. Nódulo tiroideo izquierdo.